Hallazgos: Traquea y bronquios principales permeables y de calibre normal. En el segmento lateral del lóbulo inferior derecho se observa una pequeña opacidad nodular de 4 mm. En el segmento lateral de este mismo lóbulo se observa un granuloma calcificado. En el segmento apico posterior del lóbulo superior izquierdo se observa un nódulo periférico de 3 mm., otro nódulo es visible en el segmento superior del lóbulo inferior izquierdo de 4 mm.y por último se observa un nódulo en el segmento antero medial del lóbulo inferior izquierdo de 3 mm. No se observan focos de condensación ni otros nódulos. En el mediastino los grandes vasos tienen configuración y calibre normal. Corazón de tamaño conservado. No se observan linfonodos hiliares o mediastínicos aumentados de tamaño. Nódulo tiroideo izquierdo de 1,5 cm. como hallazgo incidental.
Impresión: Cuatro pequeños nódulos pulmonares de aspecto tomográfico indeterminado. Nódulo tiroideo izquierdo.